TOMOGRAFÍA COMPUTADA DE TÓRAX

HALLAZGOS:
Árbol tráqueo bronquial principal permeable. Atelectasias basales subsegmentarias. Opacidades nodulares centro lobulillares agrupadas en ambos segmentos anteriores de los lóbulos superiores, algunas con disposición en árbol en brote y con vidrio esmerilado parchado adyacente a izquierda, así como en algunas zonas de la periferia de los lóbulos superiores. No se identifican nódulos mayores de 4 mm. Superficies pleurales y pericárdicas sin alteraciones. Corazón de tamaño normal. Tronco de la arteria pulmonar de calibre normal, mide 25 mm. Troncos supra aórticos de trayecto y calibre normales. Adenopatía epipericárdica derecha de 8 mm. Esqueleto torácico sin lesiones infiltrativas evidentes, fracturas parcialmente consolidadas de octavo y noveno arcos costales anteriores derechos. En imágenes de abdomen superior se observa signo de daño hepático crónico e hipertensión portal conocidos.

IMPRESIÓN:
Focos de bronquiolitis infecciosa en lóbulos superiores. Atelectasias subsegmetarias bi basales.